Tomografía computada de tórax

Hallazgos:
Se logra adecuado contraste a nivel de arteria pulmonar y sus ramas segmentarias. No se identifican defectos de llenado endoluminales compatibles con trombos. Arteria pulmonar de calibre normal, mide hasta 24 mm de diámetro máximo. La relación ventrículo derecho - ventrículo izquierdo es menor a 1 y no se observa desviación del tabique interventricular hacia la izquierda. Aorta toráxica y troncos arteriales supraaórticos , de calibre normal y permeables. Corazón de tamaño normal, sin derrame pericardico. Árbol tráqueo-bronquial principal de calibre normal y permeable. Atelectasia lobar inferior izquierda y subsegmentaria posterior del lóbulo superior izquierdo. Atelectasia lobar inferior derecha. Focos de condensación y en vidrio esmeriladao, de distribución en parches, en pulmón derecho. Derrame pleural izquierda. No hay neumotórax. Tubo endotraqueal bien posicionado. Linea venosa yugular interna derecha avanzada hasta vena cava superior. No se observa linfonodos mediastínicos mayores a 10 mm.

Impresión diagnóstica:
Examen negativo para tromboembolismo pulmonar actual. Atelectasia lobar inferior bilateral y subsegmentaria del lóbulo superior izquierdo. Focos múltiples de relleno alveolar en vidrio esmerilado y de condensación a derecha. Derrame pleural moderado izquierdo.